Tomografía computada de tórax
Hallazgos: Árbol tráqueo-bronquial principal permeable. Bronquiectasias cilíndricas bilaterales asociadas a imágenes de impactación bronquial, escaso vidrio esmerilado y nódulos centrolobulillares, la mayoría con morfología "árbol en brote", especialmente en el lóbulo medio. Pequeño foco de relleno alveolar periférico en el segmento medial del lóbulo medio. No se observa nódulos sospechosos. Grandes vasos mediastínicos de trayecto y calibre normal. Tronco de la arteria pulmonar mide 25 mm. Superficies pleurales sin alteraciones. No hay derrame pleural. No se observa linfonodos mediastínicos aumentados de tamaño. Corazón de tamaño normal. Sin evidencias de derrame pericárdico. Esqueleto torácico sin lesiones infiltrativas ni traumáticas.
Impresión: Bronquiectasias bilaterales y signos de bronquiolitis infecciosa.